TOMOGRAFÍA COMPUTADA DE TÓRAX
DESCRIPCIÓN DE HALLAZGOS: Tubo endotraqueal, con su extremo distal a 18 mm de la carina. Árbol traqueo-bronquial principal permeable. Atelectasia de ambos lóbulos inferiores y de la lingula. No se observan imágenes categóricas de condensación ni nódulos mayores a 3 mm. Pericardio sin alteraciones. Corazón levemente aumentado de tamaño. Grandes vasos mediastínicos de trayecto y calibre normales. No se observan linfonodos mediastínicos aumentados de tamaño. Esqueleto torácico sin lesiones.
IMPRESIÓN: Atelectasia de ambos lóbulos inferiores y de la lingula